TC de tórax
Descripción de hallazgos: Examen técnicamente adecuado, con buena opacificación de la arteria pulmonar y sus ramas, con adquisiciones en espiración. Se observa defecto de llene central del remanente de la arteria para el lóbulo inferior derecho. Además se observan otros defectos de llene periféricos, con representación distal de sus ramas a nivel de la rama al segmento anterior del lóbulo superior derecho y de segmentos antero medial y lateral del lóbulo inferior izquierdo. Tronco de la arteria pulmonar de 29 mm de diámetro. Corazón aumentado de tamaño, con relación VD/VI < 1. Grandes vasos mediastínicos sin alteraciones. La aorta ascendente mide 30 mm. Placas de ateroma calcificadas a nivel del arco aórtico, arterias coronarias, aorta descendente y tronco braquiocefálico izquierdo No se observan linfonodos mediastínicos aumentados de tamaño. Árbol traqueal permeable. Signos de lobectomía inferior derecha con material de sutura a nivel del origen del bronquio para el lobulo inferior derecho. Focos en vidrio esmerilado basales izquierdos, que pueden estar en contexto espirativo. Ocupando la cavidad pleural derecha de la colección de paredes bien definidas y captantes del medio de contraste, las cuales mide 13 por 10 cm, y que plantea diagnóstico diferencial entre una colección postquirúrgica versus empiema. Derrame pleural derecho escaso con realce lineal de las hojas pleurales, leve derrame pleural izquierdo. Fracturas antiguas en sexto y séptimo arcos costales derechos y deformidad del arco costal anterior del 4to arco costal izquierdo.
Impresión: Tromboembolismo pulmonar segmentario , sin signos de sobrecarga del VD.. Cambios postquirúrgicos de lobectomía inferior derecha con una colección delimitada en el espacio pleural, leve derrame pleural bilateral. Ateromatosis cálcica aórtica y de troncos supraaórticos.